TC DE TÓRAX

HALLAZGOS:
Vía aérea central permeable. Pulmones adecuadamente insuflados. No se evidencia alteración pulmonar intersticial. Nódulo del lóbulo inferior izquierdo de 5 mm (imagen 260). Nódulo triangular de la cisura derecha de 5 mm con características de linfonodo típico (imagen 142). Los nódulos descritos no han variado, y no observo nuevos nódulos. No hay derrame ni engrosamientos pleural ni pericárdico. Corazón y vasos mediastino de calibre y trayecto normales, bocio nodular con calcificaciones. Reservorio subcutáneo en pared torácica superior derecha con extremo de catéter en vena cava superior. No observo adenopatías mediastínicas.

IMPRESIÓN:
Nódulo pulmonar inespecífico, que permanece estable. Bocio nodular.